Hallazgos: Árbol traqueo-bronquial principal permeable, con escasas secreciones traqueales y extremo distal del tubo endotraqueal bajo, a nivel de la carina. Pulmones sin imágenes de condensación ni nódulos mayores de 5 mm. Opacidades pulmonares basales posteriores bilaterales de aspecto hipoventilatorio. Superficies pleurales y pericardio sin alteraciones. Corazón de tamaño normal. Grandes vasos mediastínicos de trayecto y calibre normales. No se observa linfonodos mediastínicos aumentados de tamaño. Esqueleto torácico sin lesiones destructivas ni infiltrativasevidentes.
Impresión: Tubo endotraqueal en situación baja. Resto del examen sin hallazgos patológicos significativos.